Tomografía computada de tórax

Descripción de hallazgos:
Traquea y bronquios principales permeables y de calibre normal. Pulmones de volumen y arquitectura normal, no se reconocen nódulos o masas. El corazón y los vasos mediastínicos presentan calibre conservado. No hay adenopatías mediastínicas, tampoco en hilios pulmonares ni supraclaviculares. Incidentalmente se ve aumento de tamaño de la tiroides.

Impresión:
Sin hallazgos de significado patológico a nivel intratorácico. Bocio.